Descripción de hallazgos:
Árbol traqueo-bronquial principal permeable. Pulmones adecuadamente insuflados. Los pequeños nódulos en control persisten del mismo número y tamaño, ninguno supera los 4 mm. No se observa focos de condensación. No se observa derrame pleural ni pericárdico. Corazón de tamaño normal. Grandes vasos mediastínicos de trayecto normal. Ateromatosis cálcica de la aorta y su cayado. Adenopatías paracardíacas derechas pequeñas y subaórtica de 10 mm, sin cambios. No se observa lesiones destructivas en el esqueleto torácico. Tornillos en cabeza humeral derecha. Secuelas de fracturas costales anteriores. Tiroides aumentada de tamaño, con nódulos bilaterales, sin cambios. Calcificación mamaria derecha.

Impresión diagnóstica:
Pequeños nódulos pulmonares indeterminados, sin cambios respecto a estudio previo. Resto sin variaciones.